INFORME DE TC DE TÓRAX
HALLAZGOS: Vía aérea principal permeable. Escasas opacidades en vidrio esmerilado subpleurales bilaterales, de predominio en el aspecto posterior de ambas bases pulmonares, posiblemente en secundarias a fenómenos hipoventilatorios. No se identifica focos de condensación ni nódulos pulmonares mayores de 6 mm. No se observa derrame pleural ni pericárdico. Corazón de tamaño normal. Grandes vasos mediastínicos de calibre normal. No se observan linfonodos mediastínicos aumentados de tamaño. Esqueleto torácico sin lesiones infiltrativas. Incidentalmente se observa esteatosis hepática difusa.
IMPRESIÓN: Tomografía computada de tórax sin hallazgos de significado patológico. Esteatosis hepática difusa.